Tomografía computada de tórax

Descripción de hallazgos:
Árbol tráqueo-bronquial principal permeable. Persistencia del compromiso intersticial pulmonar determinado por retículo intralobulillar, engrosamiento septal, opacidades en vidrio esmerilado y bronquiolectasias por tracción en ambos campos pulmonares y de predominio periférico. Comparativamente con exámenes del 2017 se aprecia mínima progresión más evidente en las bases pulmonares y en el segmento superior del lóbulo inferior izquierdo. No ha aparecido panalización. También persiste el patrón de atenuación en mosaico difuso que predomina en segmentos inferiores. No hay variaciones en el número ni tamaño de los nódulos pulmonares pericisurales bilaterales (imágenes 129, 135 y 151). Los dos nódulos sólidos del LSI (imágenes 122 y 123), tampoco muestran cambios. No se observan derrame pleural. Pericardio sin alteraciones. Corazón de tamaño normal. Grandes vasos mediastínicos de calibre y trayecto normales. Pequeñas adenopatías mediastínicas e hiliares derechas de hasta 10 mm, sin cambios. Esqueleto óseo sin lesiones traumáticas ni infiltrativas evidentes.

Impresión diagnóstica:
Control de enfermedad pulmonar difusa con elementos de fibrosis, con mínimos signos de progresión. Nódulos pulmonares bilaterales, sin cambios respecto a examen del 2017. Adenopatías mediastínicas e hiliares derechas, sin variaciones.